Hallazgos: Nódulo hipodenso en el LTD. Corazón y vasos del mediastino de calibre y trayecto normal, no se demostró adenopatía mediastínica. Pequeña placa pleural calcificada izquierda con un espesor menor a 25 mm, sin derrame pleural. Tráquea y bronquios principales permeables, pulmones bien insuflados, sin nódulos sospechosos. Nódulo calcificado de aspecto residual en el campo derecho. No se demostró derrame pericárdico.
Impresión diagnóstica: Nódulo tiroideo. Pequeña placa pleural izquierda , inespecífica.